Tomografía computada de tórax

Antecedentes clínicos:
Limitación crónica al flujo aéreo, TBC en la infancia.

Hallazgos:
Tráquea y bronquios principales permeables. Engrosamiento y calcificación de las paredes bronquiales, bronquiectasias cilíndricas bilaterales, mayores en los lóbulos inferiores e impactaciones mucosas en la vía aérea periférica. No se observa focos de condensación. Escasas opacidades en vidrio esmerilado en la periferia del lóbulo medio. Patrón de atenuación en mosaico pulmonar bilateral, con algunas áreas de menor densidad, especialmente en lóbulo medio, língula y lóbulos inferiores. Quiste pulmonar de 10 mm en el lóbulo superior derecho. No se identifica nódulos sospechosos. No se observa derrame pleural. Grandes vasos mediastínicos de calibre conservado. Calcificaciones parietales aórticas. Corazón aumentado de tamaño, a expensas de cavidades izquierdas. Calcificación del anillo mitral y en el plano valvular aórtico. No se observa derrame pericárdico. Linfonodos mediastínicos de tamaño normal. Tiroides aumentada de tamaño, con nódulos bilaterales, uno de ellos a izquierda con extensión al mediastino, presenta áreas hipodensas y algunas calcificaciones, mide 35 mm. Esqueleto torácico sin lesiones destructivas. Hemangioma del cuerpo vertebral T8. Quiste en renal izquierdo de 32 mm.

Impresión diagnóstica:
Bronquiectasias y algunos signos de bronquiolitis constrictiva. Tenue vidrio esmerilado en el lóbulo medio, que puede ser de origen inflamatorio. Bocio nodular. Ateromatosis aórtica. Cardiomegalia.